Hallazgos:
Aorta torácica de calibre y trayecto conservados en todos sus segmentos. Placas de ateroma en vasos supra aórticos y aórticos. Medidas de la aorta Segmento Medida (mm) Anillo valvular aórtico 19 Porción sinusal 33 Unión sino-tubular 24 Aorta ascendente proximal 31 Aorta ascendente distal 28 Arco aórtico transverso 26 Arco aórtico distal 25 Istmo 22 Aorta descendente 25 Aorta infradiafragmática 23 Aorta a la altura del tronco celíaco 21 Aorta a la altura de la arteria mesentérica superior 20 Aorta a la altura de las arterias renales 20 Aorta infrarrenal 18 Tronco de la arteria pulmonar de 24 mm de diámetro. Corazón de tamaño normal.Ateromatosis cálcica de arterias coronarias. Superficie pericardio sin alteraciones. Linfonodos mediastínicos de tamaño normal, algunos linfonodos calcificados. Leve derrame pleural bilateral Árbol traqueo-bronquial principal permeable. Divertículo traqueal de 14 mm en relación a la pared poster lateral, sin signos de complicación. Pulmones adecuadamente insuflados, sin imágenes de condensación ni nódulos. Se identifica en relación al esofofago distal , una imagen bien definida , espontáneamente densa , que no realza con el medio de contraste, que mide 100 x 20 mm ,sin signos de sangrado activo. Comprime el esófago a ese nivel, no se identifican engrosamiento del parénquima de aspecto neoplásico. Fracturas osteoporoticas de D8 y D6. Cambios degenerativos disco osteofiticos multisegmentarios Quiste renal izquierdo , de 10 mm de aspecto simple.

Impresión diagnóstica:
Los hallazgos descritos en relación al esófago distal , pueden corresponder a un quiste de duplicación esofágica. Derrame pleural de leve cuantía bilateral Ateromatosis aortica y coronaria. Fracturas osteoporoticas en columna dorsal según lo descrito. Quiste renal izquierdo Bosniak I